Informe de TC de tórax

Descripción de hallazgos:
Examen técnicamente adecuado, con buena opacificación de la arteria pulmonar y sus ramas. Se observan defectos de llene endoluminales compatibles con trombos en relación al aspecto distal de la arteria pulmonar izquierda, con extensión a las arterias lobular superior e inferior izquierdos, insinuándose además en el origen de las arterias de los segmentos basales lateral y posterior izquierdos, sin embargo se aprecia adecuada opacificación de las ramas distales. Tronco de la arteria pulmonar de 20 mm de diámetro. Cámaras cardiacas de tamaño conservado, con relación VD/VI < 1. Grandes vasos mediastínicos sin alteraciones. No se observan linfonodos mediastínicos aumentados de tamaño. Superficies pleurales y pericardio sin alteraciones. Árbol traqueo-bronquial principal permeable. Pulmones adecuadamente insuflados, sin imágenes de condensación ni nódulos. Finas bandas atelectásicas basales. Esqueleto torácico sin lesiones traumáticas ni infiltrativas evidentes.

Impresión:
Tromboembolismo pulmonar izquierdo según lo descrito, sin signos de sobrecarga ventricular.